TC de tórax

Hallazgos:
Árbol traqueobronquial permeable. Traqueocele posterolateral derecho. Pulmones adecuadamente insuflados, sin imágenes de condensación ni nódulos de aspecto sospechoso. Nódulo calcificado de 5 mm en segmento superior del lóbulo inferior izquierdo. Superficie pleural y pericárdica sin alteraciones. Vasos mediastínicos de calibre conservado. No se observan linfonodos aumentados de tamaño en el mediastino. Espondilosis dorsal. No se observan lesiones destructivas en el esqueleto torácico.

Impresión:
Sin hallazgos de significado patológico.